Informe de TC de tórax
Hallazgos: Vía aérea principal permeable. No se observan imágenes de condensación. Persisten, aunque en menor cantidad, nódulos y micronódulos pulmonares de distribución centrolobulillar, algunos de ellos cavitados de hasta 7 mm, de bordes bien definidos bilaterales, con predominio de ambos lóbulos superiores. Varias de las lesiones que estaban en examen previo han desaparecido completamente y han aparecido sólo 2 lesiones quísticas nuevas. Persiste enfisema paraseptal centrolobulillar bilateral de predominio en lóbulos superiores. No se observa derrame pleural ni neumotórax. Grandes vasos mediastínicos de calibre y trayecto normales. La aorta ascendente mide 30 mm y la descendente 25 mm de diámetro mayor respectivamente. El tronco de la arteria pulmonar mide 28 mm. Corazón de tamaño normal. Superficies pleurales y pericardio sin alteraciones. No se observan linfonodos mediastínicos aumentados de tamaño. Persiste imagen focal hipodensa renal derecha de 11 mm y cuerpo extraño metálico lineal abdominal paraaórtico sin cambios respecto a examen previo.
Impresión diagnóstica: Control de Histiocitosis de células de Langerhans con remisión parcial de las lesiones. Enfisema pulmonar.